TC de tórax

Hallazgos:
Examen técnicamente adecuado, con buena opacificación de la arteria pulmonar y sus ramas. No se observan defectos de llene en el árbol arterial pulmonar compatibles con trombos. Tronco de la arteria pulmonar de 24 mm de diámetro. Ateromatosis aórtica. Cámaras cardiacas de tamaño conservado, con relación VD/VI < 1. Grandes vasos mediastínicos sin alteraciones. Adenopatía subcarinal de 17 mm. Superficies pleurales y pericardio sin alteraciones. Árbol traqueo-bronquial principal permeable. Opacidades en vidrio esmerilado difusa bilateral, que comprometen todos los lóbulos pulmonares, de distribución de predominio central. Banda pleuroparenquimatosa apical derecha de aspecto cicatricial. Esqueleto torácico sin lesiones.

Impresión:
Examen sin evidencias de tromboembolismo pulmonar. Opacidad en vidrio esmerilado difusa bilateral, con patrón indeterminado para COVID-19.